Tomografía computada de tórax
Hallazgos: Vía aérea principal permeable, con escasas secreciones en la tráquea. No se observa focos de condensación ni nódulos pulmonares. Bandas atelectásicas en la língula. No se identificó derrame pleural. Grandes vasos mediastínicos de calibre conservado, permeables, calcificaciones parietales aórticas. Corazón con leve aumento de tamaño de la aurícula izquierda, no se observa derrame pericárdico. Masa con densidad de partes blandas en el mediastino paracardíaca derecha, de densidad homogénea, de márgenes bien delimitados, con finas calcificaciones pequeñas excéntricas y vascularizada, de aproximadamente 73 x 53 mm en su mayores dimensiones en el plano axial, impronta la aurícula derecha y contacta la VCS, existiendo un fino plano de clivaje adiposo entre ambas estructuras, no presenta alteraciones del tejido adiposo circundante. Leve dilatación de las venas tributarias de las VCS adyacentes. No se observaron adenopatías ni lesiones óseas destructivas.
Impresión diagnóstica: Masa de partes blandas de aspecto neoplásico paracardíaca derecha, según lo descrito. Leve dilatación de aurícula izquierda. Ateromatosis aortica.